Tomografía computada de tórax

Hallazgos:
Árbol traqueo-bronquial principal permeable. Disminución de volumen global del lóbulo medio. No se observa imágenes de condensación. En el segmento anterior del lóbulo superior izquierdo se observa un nódulo sólido de 4 mm (Imagen 109) Nódulo sólido triangular de 3 mm ubicado en el segmento lingular. (Imagen 181), con aspecto de linfonodo intrapulmonar. Pequeño nódulo subpleural calcificado derecho de 2 mm, benigno. Bandas atelectásicas en segmentos posteriores de ambos lóbulos inferiores. Imagen cistoídea lobar superior derecha. Superficie plural y pericardio sin alteraciones. Corazón de tamaño normal. Ateromatosis calcificada aórtica. El tronco de la arteria pulmonar se encuentra levemente aumentado de calibre, mide 31 mm de diámetro. Resto de vasos de calibre y trayecto conservados. No se observa linfonodos mediastínicos aumentados de tamaño. Esqueleto torácico sin lesiones traumáticas ni infiltrativas. Aumento de cifosis dorsal. Hernia hiatal. Quiste hepático del segmento VI de 36 mm, de aspecto simple, sin cambios de tamaño en relación a tomografía computada de abdomen de enero 2017.

Impresión:
Leve aumento de calibre de la arteria pulmonar. Ateromatosis calcificada aórtica.